Antecedentes clínicos: Cáncer de mama derecha grado al año 2011. Metástasis supraclavicular izquierda. No se cuenta con exámenes previos para comparar.
Hallazgos: Tráquea y bronquios permeables, de calibre conservado. Parénquima pulmonar sin nódulos sospechosos. Leves cambios cicatriciales periféricos en el lóbulo medio con aspecto de secuelas actínicas. Superficies pleurales normales, sin derrame. Grandes vasos mediastínicos de trayecto y calibre normal. Corazón de tamaño normal. No se observan linfonodos hiliares o mediastínicos aumentados de tamaño. Cambios quirúrgicos y de reconstrucción de la mama derecha. Estructura ósea de aspecto normal. No se observan evidentes lesiones expansivas en la regiones cervicales o claviculares en este estudio. No se observan adenopatías cervicales, en relación a los vasos subclavios o axilares.
Impresión: Ca de mama derecha operado. Sin hallazgos actuales de lesiones secundarias.